Tomografía computada de tórax
Hallazgos: Examen limitado parcialmente por artefacto de movimiento e hipoinsuflación. Árbol traqueo-bronquial principal permeable. No se observa imágenes de condensación ni nódulos sospechosos. Pequeño nódulo calcificado de 2 mm lobar superior derecho, benigno. Algunas imágenes parcheadas de menor atenuación pulmonar, posiblemente por hipoventilación. Superficie pleural y pericardio sin alteraciones. Corazón de tamaño normal. Grandes vasos mediastínicos de calibre y trayecto conservados. Pequeñas placas ateromatosas calcificadas aórticas. No se observa linfonodos mediastínicos aumentados de tamaño. Esqueleto torácico sin lesiones traumáticas ni infiltrativas evidentes. Esófago torácico dilatado, con contenido líquido. Hernia hiatal por deslizamiento.
Impresión: Ateromatosis aórtica. Hernia hiatal.